TC de tórax

Hallazgos:
Tráquea y bronquios principales permeables. Pulmones adecuadamente insuflados, sin imágenes de condensación. Múltiples pequeños nódulos pulmonares bilaterales de distribución aleatoria, algunos de ellos cavitados, de distintos tamaños, que varían entre 1 y 6 mm. Superficies pleurales y pericardio sin alteraciones. Corazón de tamaño normal. Grandes vasos mediastínicos de trayecto y calibre conservado. Calcificación parietal en tronco arterial braquiocefálico derecho. No se identifica linfonodos mediastínicos aumentados de tamaño. Esqueleto torácico sin lesiones traumáticas ni de aspecto agresivo.

Impresión:
Nódulos pulmonares bilaterales compatibles con implantes secundarios.